TC de tórax

Antecedentes clínicos:
Neoplasia colorrectal. Se compara con tomografía de 10 de diciembre de 2019.

Hallazgos:
Vía aérea permeable. Parénquima sin focos de condensación ni nódulos sospechosos. Pleura normal. Aorta y arteria pulmonar de calibre conservado. Vía venosa en vena cava superior. Corazón normal. Linfonodos hiliares mediastínicos de tamaño normal. Esófago de grosor conservado. Estructura ósea sin lesiones destructivas o infiltrativas.

Impresión diagnóstica:
Examen sin evidencia de diseminación torácica.